TC de tórax
Descripción de hallazgos: Arbol traqueobronquial principal permeable. Foco de condensación caracterizado por áreas de relleno alveolar, aumento de la densidad en vidrio esmerilado y algunos septos engrosados, que comprometen fundamentalmente los segmentos basales del lóbulo inferior izquierdo, no se observa áreas de necrosis. Derrame pleural izquierdo de muy escasa cuantía, sin realce de las hojas pleurales. Adenopatía de 13 mm con centro hipodenso en el hilio pulmonar izquierdo. Linfonodos aumentados de tamaño de ubicación paratraqueal inferior a nivel del mediastino. Grandes vasos mediastínicos de calibre y trayecto normal, permeables. Corazón de tamaño normal. No hay alteraciones pericárdicas.
Impresión: Foco de condensación asociado a adenopatías regionales comprometiendo el lóbulo inferior izquierdo. Leve derrame pleural izquierdo.